Hallazgos: Examen técnicamente adecuado, con buena opacificación de la arteria pulmonar y sus ramas. No se observan defectos de llene en el árbol arterial pulmonar compatibles con trombos. Tronco de la arteria pulmonar de 29 mm de diámetro. Cardiomegalia global. Aorta torácica con extensas placas de ateroma mixtas. Aneurisma fusiforme del segmento distal de la aorta torácica descendente, previo a la emergencia del tronco celíaco, que mide hasta 39 mm de diámetro transverso. No se observan linfonodos mediastínicos aumentados de tamaño. Algunos linfonodos calcificados de hasta 6 mm. Superficies pleurales y pericardio sin alteraciones. Artefacto de movimiento respiratorio lo que limita la evaluación del parénquima. Árbol traqueo-bronquial principal permeable. Atelectasia parcial del lóbulo superior derecho con algunas bronquiolectasias por tracción, de aspecto cicatricial y atelectasia parcial del lóbulo medio y del lóbulo inferior izquierdo. No se identifican focos de condensación ni nódulos pulmonares sospechosos. Esqueleto torácico sin lesiones. Cicatrices renales bilaterales.
Impresión: Examen sin evidencias de tromboembolismo pulmonar. Cardiomegalia global severa. Aneurisma de la aorta torácica descendente. Extensa ateromatosis aórtica mixta. Cicatrices renales bilaterales.